Hallazgos:
Vía aérea principal permeable. No han aparecido nuevos nódulos pulmonares sospechosos. Actualmente no es visible pequeño nódulo de 2 mm del segmento basal anteromedial del lóbulo inferior izquierdo. El resto de los nódulos menores de 5 mm no presenta cambios. No se identifican focos de condensación. Trazas de enfisema pulmonar centrolobulillar, sin cambios. No se observa derrame pleural ni pericárdico. Las pequeñas adenopatías hiliares y mediastínicas descritas anteriormente, persisten sin cambios. Corazón de tamaño normal. Grandes vasos mediastínicos de calibre y trayecto conservado. Ateromatosis aórtica Persisten las lesiones óseas en los cuerpos vertebrales, esternón, costal y diáfisis humeral izquierda. Fractura no desplazada del séptimo arco costal derecho conocida, con mayor reacción perióstica.

Impresión:
Matástasis óseas sin cambios significativos.